INFORME DE TC DE TÓRAX

DESCRIPCIÓN DE HALLAZGOS:
Arbol tráqueo bronquial principal permeable. Estructuras vasculares y mediastínicas sin alteraciones. No se observa linfonodos mediastínicos aumentados de tamaño. Pulmones de volumen conservado. En el segmento superior del lóbulo inferior izquierdo se observa 3 pequeños nódulos adosados a la cisura, no mayores de 3 mm. de diámetro. No se observa derrame pleural. Cámaras cardíacas de tamaño normal.